TC de tórax
Antecedentes: SDRA. Se compara con tomografía reciente del 7 de mayo.
Hallazgos: Traqueostomía sin cambios de posición. Vía aérea principal permeable, con algunas secreciones en la tráquea. Persiste foco de condensación necrotizante que compromete fundamentalmente el segmento superior del lóbulo inferior derecho. No han aparecido otros focos de condensación. No se observa neumotórax o derrame pleural significativo. Sonda enteral avanzada a abdomen. Catéter central derecho con extremo distal en vena cava superior. Resto sin cambios significativos.